TC DE TÓRAX

HALLAZGOS:
Se obtiene contraste adecuado de la arteria pulmonar y sus ramas. Tronco de la arteria pulmonar de calibre normal. No se observa defecto de llene sugerente de trombo, hasta ramas segmentarias. Cámaras cardíacas de tamaño normal. Árbol tráqueo-bronquial principal permeable. Grandes vasos mediastínicos de trayecto y calibre normal. Pulmones bien insuflados, sin sombras de condensación ni nódulos. No se observa derrame pleural. No se observa linfonodos mediastínicos aumentados de tamaño.

IMPRESIÓN DIAGNÓSTICA:
Examen negativo para tromboembolismo pulmonar